Descripción de hallazgos:
Árbol tráqueo-bronquial principal permeable. Grandes vasos mediastínicos de trayecto y calibre normal. Pulmones bien insuflados, sin sombras de condensación , nódulo de 2 mm.lingular inferior. Banda atelectásica en lóbulo medio No se observa derrame pleural. Linfonodos axilares de hasta 10mm, linfonodos mediastínicos menores de 10mm. Corazón de tamaño normal. Tiroides aumentada de tamaño, heterogenea. El timo aparece difusamente aumentado de tamaño, con un espesor de 15 mm., en este estudio no contrastado no se reconoce masas timicas.

Impresión:
Aspecto de importante hiperplasia tímica. Bocio. Diminuto nódulo pulmonar probablemente benigno, banda atelectásica en lóbulo medio.